Tomografía computada de tórax
Descripción de hallazgos: Arbol tráqueo bronquial principal permeable. Parénquima sin imágenes de condensación. Pequeño nódulo subpleural calcificado en el segmento apicosposterior del lóbulo superior izquierdo, benigno. No se observa linfonodos mediastínicos aumentados de tamaño. Corazón de tamaño normal. Pericardio sin alteraciones. Grandes vasos mediastínicos de trayecto y calibre normales. No se observa derrame pleural. Esqueleto torácico sin lesiones destructivas.
Impresión: Examen sin hallazgos significativos.